Informe de TC de tórax
Hallazgos: Árbol traqueobronquial principal permeable. No se identifica imágenes de condensación ni nódulos sospechosos. Superficies pleurales y pericárdica sin alteraciones. Corazón de tamaño normal. Grandes vasos mediastínicos de calibre y trayecto habitual. Ateromatosis aórtica. No se identifica linfonodos mediastínicos mayores de 10 mm. Rectificación de la cifosis dorsal fisiológica. No se identifica lesiones óseas agresivas. Osteocondrosis dorsal. Pectus excavatum. No hay evidencia de una colección paraesofágica en este estudio. Pequeñas hernias de Bochdalek bilateral, con contenido graso, sin signos de complicación.
Impresión diagnóstica: Ateromatosis aórtica.